TC de tórax

Hallazgos:
Tráquea y bronquios principales permeables, de calibre normal. Cambios quirúrgicos de lobectomía superior izquierda. El nódulo en vidrio esmerilado del segmento posterior del lóbulo superior derecho (imagen 121) de similar tamaño que en el estudio anterior (15 mm). No presenta componente sólido en su interior. El nódulo sólido en el segmento apical del lóbulo superior derecho (imagen 56) mide 4mm (antes 4mm). Otras opacidades en vidrio esmerilado visible previamente tampoco presentan cambios La lesión quística multilocular del segmento anterior del lóbulo superior derecho permanece sin cambios. Superficies pleurales normales. Trazas de enfisema centrilobulillar. Corazón de tamaño aumentado. Grandes vasos mediastínicos de trayecto y calibre conservado. Placas de ateroma calcificadas y no calcificadas en arterias coronarias, aorta, vasos supraórticos, origen de tronco celiaco, arteria renal derecha. Vasculatura pulmonar sin alteraciones. Linfonodos mediastínicos de tamaño normal. Esqueleto torácico sin lesiones infiltrativas. Mastectomía izquierda. Clips en mama derecha.

Impresión:
Nódulo subsólido lóbulo superior derecho sin cambios. El resto de las opacidades en vidrio esmerilado tampoco presentan variaciones significativas. Nódulo sólido apical derecho sin variaciones. Enfisema pulmonar. Ateromatosis aortocoronaria, de vasos supraaórticos y ramas de la aorta abdominal visibles en esta serie.